Tomografía computada de tórax

Descripción de hallazgos:
Tráquea y bronquios de calibre normal, permeables. Granuloma calcificado de 2 mm en lóbulo medio. Banda atelectásica en segmento lingular del lóbulo superior izquierdo. Arteria pulmonar de calibre normal. Defectos de llene tromboembólicos agudos no recanalizados en arterias lobar del lóbulo medio y segmentarias para lóbulo medio, lóbulo inferior derecho, língula y subsegmentarias del lóbulo inferior izquierdo. No hay evidencia derrame pleural. Corazón de tamaño normal. Aorta de calibre y trayecto normales. Vena cava superior y troncos vasculares supraaórticos calibres normales. No se identifican adenopatías mediastínicas ni axilares. Nódulo mamario izquierdo de 20 mm. No se identifican lesiones óseas destructivas.

Impresión diagnóstica:
Control de Tu anexial operado. No hay evidencias de compromiso metastásico por su enfermedad de base. Tromboembolismo pulmonar agudo en arterias lobares y segmentarias pulmonares bilaterales. Atelectasia subsegmentaria en lóbulo superior izquierdo. Nódulo mamario izquierdo.